Informe de TC de tórax

Hallazgos:
Árbol tráqueo-bronquial principal permeable, bronquiectasias en racimo en segmento medial del lóbulo medio, y lóbulo inferior derecho, algunas con nivel hidroaéreo. Pulmones bien insuflados, áreas en vidrio esmerilado en lóbulos inferiores de mayor cuantía a derecha. Grandes vasos mediastínicos de trayecto y calibre normal. Arteria bronquial derecha dilatada, nace de la cara anterolateral derecha de la aorta descendente a nivel de T6. Igualmente se ve ramas sistémicas transpleurales irrigando parénquima pulmonar del lóbulo medio, desde la mamaria derecha y frénica derecha. No se observa derrame pleural. No se observa linfonodos mediastínicos aumentados de tamaño. Corazón de tamaño normal.

Impresión:
Bronquiectasias en racimo en lóbulos inferiores y lóbulo medio. Áreas en vidrio esmerilado a nivel del lóbulo inferior derecho que pueden corresponder a áreas de hemorragia. Dilatación de arteria bronquial derecha, colaterales sistémicas traspleurales.